INFORME DE TC DE TÓRAX
ANTECEDENTES CLÍNICOS: Sd ictérico, sospecha de Tu periampular.
HALLAZGOS: Tráquea y bronquios de calibre normal, permeables. No se identifica lesiones nodulares pulmonares ni áreas de condensación. Bandas atelectásicas bibasales. Superficies pleurales lisas. Corazón de tamaño normal. Calcificaciones coronarias. Arteria pulmonar de calibre conservado. Aorta de calibre normal, elongada, con placas de ateroma calcificadas en las paredes. No se identifica adenopatías mediastínicas. Nódulo tiroideo calcificado en istmo de 7 mm. No se identifica lesiones óseas destructivas. Pequeña hernia hiatal.
IMPRESIÓN DIAGNÓSTICA: Ateromatosis aortocoronaria. Nódulo tiroideo.